Informe de TC de tórax
Descripción de hallazgos: Bronquiectasias cilíndricas y varicosas en el segmento posterior del LSD y en el segmento superior del LII, asociado a algunas áreas de impactación mucosa distal. Escasas bronquiectasias, adyacentes a una banda cicatricial, en segmento apicoposterior de lóbulo superior izquierdo. Buena opacificación de la arteria pulmonar y sus ramas. No se observan defectos de llene en el árbol arterial pulmonar compatibles con trombos. Tronco de la arteria pulmonar de 31 mm de diámetro. Cámaras cardiacas de tamaño conservado, con relación VD/VI < 1. Grandes vasos mediastínicos sin alteraciones. Dilatación de las arterias bronquiales bilaterales, de mayor magnitud la derecha, que miden hasta 4 mm de diámetro. Las arterias bronquiales nacen de la aorta descendente. Dilatación de las arterias intercostales del 3er y 4to espacios derechos, que presentan relación con las bronquiectasias previamente descritas. Opacidades centrolobulillares en vidrio esmerilado bilateral de predomino lóbulos inferiores. No se observan linfonodos mediastínicos aumentados de tamaño. Superficies pleurales y pericardio sin alteraciones. Árbol traqueo-bronquial principal permeable. No se observan imágenes de condensación. Esqueleto torácico sin lesiones traumáticas ni infiltrativas evidentes.
Impresión diagnóstica: Bronquiectasias agrupadas en segmentos posterior del lóbulo superior derecho y superior del LII. Dilatación de arterias bronquiales bilateral. Dilatación de las arterias de los 3ro y 4to espacios intercostales. Opacidades centrolobulillares difusas que pudieran estar en contexto inflamatorio - infeccioso o secundario a hemorragia pulmonar recurrente. Dilatación leve del tronco de la arteria pulmonar.